TC DE TÓRAX

HALLAZGOS:
Árbol tráqueo-bronquial principal permeable. Grandes vasos mediastínicos de trayecto y calibre normal. Calcificaciones leves del arco y aorta descendente. Pulmones bien insuflados, sin areas de condensación ni nódulos. Leve enfisema paraseptal en los vértices pulmonares. Opacidad plana del ápice derecho de aspecto residual. No se observa derrame pleural. No se observa linfonodos mediastínicos aumentados de tamaño. Corazón de tamaño normal. Fracturas de 4° y 5° arcos costales anteriores a izquierda.

IMPRESIÓN:
Enfisema pulmonar leve. Fracturas costales.